Informe de TC de tórax
Descripción de hallazgos: Árbol traqueo-bronquial principal permeable. No se identifican imágenes de condensación. Pequeños nódulos calcificados bilaterales, benignos. No se identifican cambios en el pequeño nódulo sólido subpleural en el segmento basal lateral del lóbulo inferior derecho, mide 4 mm (imagen 196). Superficies pleurales normales. Aorta torácica y arteria pulmonar de calibre conservado. Corazón de tamaño normal. No se observan adenopatías hiliares o mediastínicas. Estructura ósea sin lesiones destructivas o infiltrativas. Ganglio axilar derecho levemente aumentado de tamaño, sin cambios.
Impresión: Pequeño nódulo pulmonar basal derecho inespecífico, sin cambios.